TOMOGRAFÍA COMPUTADA DE TÓRAX

HALLAZGOS:
Examen limitado por artefacto de movimiento respiratorio y adquisición en espiración. Árbol traqueo bronquial principal permeable. Atelectasia segmentaria basal izquierda. Moderado enfisema centroacinar, de predominio en lóbulos superiores, mayor a derecha. En el segmento posterior del lóbulo superior derecho se observa nódulo de 4 mm con calcificación central (imagen 100), benigno. En el lóbulo inferior derecho se observan otros nódulos de hasta 3 mm, la mayoría calcificados (imagen 195 y 151). Opacidades parchadas en vidrio esmerilado bilaterales, de predominio izquierdo aparentemente por hipoinsuflación. Derrame pleural bilateral, leve a derecha y leve-moderado a izquierda, mayor que en tomografía de abdomen del 27 de noviembre de 2016. Corazón levemente aumentado de tamaño. No se observa derrame pericárdico. Tronco de la arteria pulmonar mide 28 mm. Grandes vasos mediastínicos de trayecto normal. Placas de ateroma calcificadas aórtica y de arterias coronarias. Linfonodo mediastínicos de tamaño conservado. Esqueleto torácico sin lesiones infiltrativas evidentes. Secuelas de fracturas costales anteriores derechas. Sonda enteral avanzada hacia abdomen. Catéter yugular derecho con extremo distal en insinuado vena cava superior.

IMPRESIÓN DIAGNÓSTICA:
Derrame pleural bilateral, mayor a izquierda. Enfisema pulmonar moderado. Ateromatosis cálcica aorto - coronaria.